Tomografía computada de tórax
Hallazgos: Árbol traqueo bronquial principal permeable. Persiste compromiso pulmonar difuso con finas opacidades reticulares y engrosamiento de septos interlobulillares que se distribuyen en forma homogénea en ambos campos pulmonares. Ha disminuido el componente en vidrio esmerilado. Las imágenes de fibrosis, caracterizada por la presencia de bronquiolectasias por tracción, permanece estable. No se observa panalización. Las imágenes de broncocele en el pulmón derecho no presenta cambios. Persiste masa pulmonar en el segmento superior del lóbulo inferior derecho, con discreta disminución de su diámetro transveso. Mantiene signos de condensación adyacente a la masa y una pequeña imagen aérea en su polo superior. Arteria pulmonar de calibre aumentado, mide 32 mm. Hipertrofia de arteria bronquial derecha, vista en examen previo. Resto de los vasos mediastínicos de calibre normal, con algunas calcificaciones del arco aórtico. Corazón de tamaño normal. No observo derrame pericárdico ni pleural. No observo lesiones óseas traumáticas ni destructivas.
Impresión diagnóstica: Enfermedad pulmonar difusa con disminución del componente en vidrio esmerilado y estabilidad de las imágenes de fibrosis. Persiste broncocele y masa pulmonar del pulmón derecho, sin variaciones significativas respecto a exámenes previos Ateromatosis cálcica aórtica. Leve dilatación de la arteria pulmonar.